TC DE TÓRAX

DESCRIPCIÓN DE HALLAZGOS:
Tráquea y bronquios principales permeables. En el parénquima pulmonar se observan incontables nódulos distribuidos al azar con tamaños que varían entre 3 y 12 mm de diámetro y son compatibles con implantes secundarios. No se observan focos de condensación. Superficies pleurales normales. Grandes vasos de calibre normal. Arteria subclavia derecha aberrante como variante. El diámetro del origen de la arteria subclavia es de 1.4 cm. Corazón de tamaño normal. No se observan linfonodos hiliares o mediastínicos aumentados de tamaño. Adenopatías axilares izquierdas, la mayor de ellas de 2.7 cm.

IMPRESIÓN DIAGNÓSTICA:
Hallazgos compatibles con enfermedad metastásica pulmonar. Adenopatías axilares izquierdas. Indispensable correlación histológica.